Informe de TC de tórax
Hallazgos: Árbol traqueo bronquial principal permeable. Leve engrosamiento bronquial. Derrame pleural izquierdo leve con engrosamiento difuso de la pleura de contorno liso, sin imágenes nodulares evidentes. Diminución de volumen pulmonar izquierdo con dos áreas de atelectasia redonda, una de ellas ubicadas del lóbulo inferior y otra en la língula, con bandas parenquimatosas adyacentes. No se observan masas sospechosas. Derrame pleural derecho leve a moderado, sin signos de tabicación, con atelectasia pasiva en el lóbulo inferior que compromete los segmento basal. Leve vidrio esmerilado adyacente. Vía esmerilado distribución centrolobulillar en la base del hemitórax derecho, inespecífico. Aorta de calibre normal. Leve ateromatosis cálcica aórtica. Corazón aumentado de tamaño con crecimiento del ventrículo izquierdo. Relación VD/VI menor a 1. Pericardio sin alteraciones. Aumento de calibre del tronco de la arteria pulmonar hasta 30 mm. Algunos linfonodos paratraqueales derechos superiores e inferiores aumentados de tamaño, hasta 10 mm. No se observan lesiones óseas traumáticas ni destructivas en el esqueleto toráxico. Pequeñas adenopatías parietales izquierdas, subpleurales.
Impresión: Derrame pleural izquierdo de aspecto crónico. Disminución de volumen global pulmonar izquierdo con atelectasia redonda en el LS e inferior. Derrame pleural derecho leve a moderado. Atelectasia pasiva del lóbulo inferior. Cardiomegalia. Aumento de calibre del tronco de la arteria pulmonar. El vidrio esmerilado basal derecho descrito puede estar en contexto de cambios inflamatorios.